TC de tórax
Descripción de hallazgos: Árbol traqueo-bronquial principal permeable. Broncolitos calcificados en el lóbulo superior derecho. El compromiso intersticial fibrosante caracterizado por abundante panalización subpleural bilateral con gradiente ápico-basal, retículo y bronquiolectasias por tracción, ha progresado moderadamente en extensión al comparar con estudio previo. También existe mayor diminución del volumen, particularmente de los lóbulos inferiores. En este estudio se han agregado imágenes de condensación y relleno alveolar que comprometen los segmentos lateral del LM y segmentos basales anteromedial y lateral del LII. No se observa nódulos sospechosos. Nódulos calcificados bilaterales benignos. Enfisema paraseptal en los lóbulos superiores, estable. No se observa derrame pleural. Pericardio sin alteraciones. Corazón de tamaño normal. Múltiples placas ateromatosas parcialmente calcificadas en aorta, Dilatación del arco aórtico que alcanza un calibre de 35 mm. Resto de los segmentos torácicos aórtico de calibre normal. El tronco arteria pulmonar mide 27 mm. También se aprecian placas de ateroma calcificadas en subclavia derecha, en origen de arteria mesentérica superior y en vasos coronarios. No se observa adenopatías mediastínicas. Esqueleto torácico sin lesiones agresivas. Secuela de fractura consolidada del tercer arco costal anterior derecho. Granulomas hepáticos.
Impresión diagnóstica: Extensa enfermedad pulmonar difusa fibrosante, con patrón compatible con UIP, que ha progresado respecto estudio de 2017. Han aparecido focos de condensación en lóbulo medio y lóbulo inferior izquierdo, que si bien impresionan de origen infeccioso agregado, también pueden reflejar exacerbación aunque parece menos probable. Dilatación del arco aórtico. Ateromatosis aórtica, coronaria y de ramas de la aorta.